Descripción de hallazgos:
Tráquea y bronquios permeables y de calibre normal. No se observan nódulos pulmonares. La opacidad nodular visible en el lóbulo inferior derecho en el estudio previo ya no se observa. Superficies pleurales normales. Grandes vasos de configuración y calibre conservado. Corazón de tamaño normal. Pericardio sin alteraciones. Linfonodos mediastínicos normales. Catéter de quimioterapia con extremo en vena cava superior.

Impresión:
Examen sin hallazgos de significado patológico.